Informe de TC de tórax
Hallazgos: Árbol traqueo-bronquial principal permeable. No se identifican imágenes de condensación ni nódulos mayores de 4 mm. Pequeños nódulos de 2 mm pulmonares derechos (im 35 y 80), que impresionan corresponder a fenómenos de impactación mucosa. Superficies pleurales y pericardio sin alteraciones. Corazón de tamaño normal. Ateromatosis coronaria. Grandes vasos mediastínicos de calibre y trayectos normales. Placas de ateroma parietales aórticas. No se observan linfonodos mediastínicos mayores de 10 mm. Linfonodos hiliares de hasta 8 mm. Reservorio para quimioterapia en tejido subcutáneo de región infraclavicular derecha con catéter cuyo extremo distal se ubica en vena cava superior. Esqueleto torácico sin lesiones óseas de aspecto agresivo.
Impresión: Linfonodos hiliares levemente aumentados de tamaño, inespecíficos.